Tomografía computada de tórax
Hallazgos: Examen técnicamente adecuado, con buena opacificación de la arteria pulmonar y sus ramas. No se observan defectos de llene en el árbol arterial pulmonar hasta nivel segmentario, compatibles con trombos. Tronco de la arteria pulmonar de 22 mm de diámetro. Cámaras cardiacas de tamaño conservado, con relación VD/VI < 1. Grandes vasos mediastínicosde disposición normal. No se observa linfonodos mediastínicos aumentados de tamaño. Superficies pleurales y pericardio sin alteraciones. Árbol traqueo-bronquial principal permeable. Pulmones adecuadamente insuflados, sin imágenes de condensación ni nódulos. Atelectasia subsegmentaria basal izquierda. Nódulos tiroideos en istmo y lóbulo izquierdo de hasta 19mm., de aspecto quístico.
Impresión: Examen sin evidencias de tromboembolismo pulmonar. Nódulos tiroídeos, se sugiere estudio dirigido.